Antecedentes: Obs tromboembolismo pulmonar. Dolor abdominal.
Descripción de hallazgos: En el territorio vascular pulmonar no se observan defectos de llene que sugieran trombos. El tronco de la arteria pulmonar de calibre normal, mide 24 mm. Corazón de tamaño normal, sin signos sobrecarga derecha. Aorta torácica trayecto y calibre conservado. Linfonodos hiliares y mediastínicos normales. Tráquea y bronquios permeables. No se observan focos de condensación o nódulos. Superficies pleurales normales. Estructura ósea sin lesiones. Leve neumoperitoneo.
Impresión: Examen sin hallazgos sugerentes de tromboembolismo pulmonar.